TC de tórax

Antecedentes:
Control aspergilosis pulmonar en tratamiento. Se compara con TC del tórax del 11-02-2019.

Descripción de hallazgos:
Tráquea y bronquios fuente permeables. Persiste oclusión completa del bronquio interlobar izquierdo. Secreciones en el bronquio fuente izquierdo. Foco de relleno alveolar heterogéneo que compromete por completo el lóbulo inferior izquierdo con extensión hacia el segmento apicoposterior de lóbulo superior izquierdo y del segmento lingular, asociado a áreas de vidrio esmerilado, no ha presentado cambios significativos respecto estudio previo. Leve aumento del derrame pleural izquierdo, siendo de moderada cuantía, con densidad de agua y sin signos de loculación. Laminar derrame pleural derecho. Nódulo sólido del segmento basal anterior del lóbulo inferior derecho no ha presentado cambios. No han aparecido nuevos nódulos. Corazón de tamaño normal. Leve a moderado derrame pericárdico, algo mayor que en examen previo. Grandes vasos mediastínicos de trayecto y calibre normal. El tronco de la arteria pulmonar mide 26 mm. Ateromatosis calcificada aortica. Disminución de tamaño de las adenopatías mediastínicas, siendo la mayor paratraqueal inferior izquierda de 11 mm. Adenopatías axilares izquierdas sin variaciones. Catéter subclavio derecho con extremo distal en vena cava superior. Resto sin cambios.

Impresión diagnóstica:
Extensa condensación del lóbulo inferior izquierdo no ha presentado variaciones significativas. Leve aumento del derrame pleural izquierdo. Diminución del tamaño de las adenopatías mediastínicas. Resolución del derrame pleural derecho. Resto sin cambios.